Hallazgos: Vía aérea principal permeable, con algunas secreciones en el lumen de la tráquea y bronquio fuente izquierdo. Tubo traqueal en posición baja, a 17 mm de la carina. No se observa focos de condensación ni nódulos de carácter sospechoso. Atelectasias segmentarias bibasales. Derrame pleural laminar bilateral. Grandes vasos mediastínicos permeables. Placas de ateroma parcialmente calcificadas aórticas y en troncos supraaórticos. Corazón de tamaño normal. No se observa derrame pericárdico. Calcificaciones coronarias. No se observa adenopatías. Catéteres centrales derechos con extremos en vena cava superior. Sonda enteral avanzada a abdomen. No se observa lesiones óseas destructivas.
Impresión diagnóstica: Derrame pleural laminar bilateral y atelectasia bibasales. Ateromatosis aortocoronaria.